HALLAZGOS:
Vía aérea principal permeable. No se observa focos de condensación. Atelectasia completa del lóbulo inferior izquierdo y parcial del lóbulo superior. Atelectasias subsegmentarias basales derechas. Extenso derrame pleural izquierdo, con densidad de agua, sin realce de las hojas pleurales y con contorno convexo en el lóbulo superior. Derrame pleural laminar derecho. No se observa neumotórax. Grandes vasos mediastínicos permeables y de calibre conservado. Placas de ateroma calcificadas parietales aórticas y en el origen de los troncos supraaórticos. Corazón de tamaño normal. Leve derrame pericárdico en el receso inferior. Calcificaciones en arterias coronarias. Pequeñas adenopatías cervicales inferiores izquierdas de hasta 12 mm. Linfonodo paracardíaco derecho de 6 mm. Fracturas vertebrales múltiples dorsales y lumbares, con preservación del alineamiento del muro posterior vertebral. Secuela de fractura del séptimo arco costal derecho.

IMPRESIÓN DIAGNÓSTICA:
Extenso derrame pleural izquierdo, con signos de loculación. Derrame pleural laminar derecho. Ateromatosis aortocoronaria. Pequeñas adenopatías cervicales inferiores izquierdas.